TC de tórax

Descripción de hallazgos:
Árbol traqueo bronquial principal permeable. Pulmones sin imágenes de condensación ni nódulos de aspecto sospechoso. Nódulos calcificados benignos. Leve enfisema paraseptal y centrolobulillar, sin cambios significativos. Superficies pleurales y pericardio sin alteraciones. Corazón de tamaño normal. Grandes vasos mediastínicos de calibre y trayecto normales. No se observa linfonodos mediastínicos aumentados de tamaño. Linfonodos hiliares derechos aumentados de tamaño hasta 12 mm, sin cambios. Leve aumento de densidad en elementos posteriores de la 9ª vértebra torácica, sin cambios significativos respecto a estudios disponibles del 2016. Glándula tiroides heterogénea y aumentada de tamaño.

Impresión diagnóstica:
Adenopatías hiliares derechas, sin cambios. Leve enfisema pulmonar. Bocio.